TC de tórax

Hallazgos:
Vía aérea central principal permeable. No se identifican focos de condensación ni nódulos pulmonares sospechosos. Corazón de tamaño normal. Pericardio fino, sin derrame. Calcificaciones en vasos coronarios. Aorta torácica de calibre normal, con placas ateromatosas calcificadas en región sinusal, en arco aórtico y en aorta descendente. Troncos de supraaórticos permeables. Como variante anatómica la arteria vertebral izquierda nace desde el arco aórtico. Leve dilatación del tronco de la arteria pulmonar y es ramas principales, que miden hasta 31 mm. No se observa derrame pleural. Algunos linfonodos calcificados cervicales bajos. Linfonodos epipericárdicos de hasta 5 mm. Pequeña adenopatía en ligamento pulmonar para aórtica derecha de 7 mm. El resto de linfonodos mediastínicos menores de 10 mm. Esqueleto torácico sin lesiones agresivas evidentes. Tiroides con nódulos hipodensos de hasta 10mm.

Impresión:
Estudio sin evidencia de diseminación pulmonar de primario conocido. Pequeña adenopatía para aórtica derecha, indeterminada.. Dilatación del tronco de la arteria pulmonar y sus ramas principales. Ateromatosis aórtica y de vasos coronarios. Nódulos tiroideos bilaterales.